TC DE TÓRAX

HALLAZGOS:
Árbol traqueo-bronquial principal permeable. Múltiples opacidades en vidrio esmerilado y pequeños focos de condensación rodeadas por vidrio esmerilado, de distribución difusa, en ambos campos pulmonares. No se observa derrame pleural. Corazón de tamaño normal. Pericardio sin alteraciones. Grandes vasos mediastínicos de calibre y trayecto normales. Linfonodos mediastínicos levemente aumentados de tamaño hasta 11 mm. Esqueleto torácico sin lesiones infiltrativas ni traumáticas evidentes. Pequeña imagen esclerótica de aspecto no agresivo en la tercera costilla izquierda. Hígado de contornos nodulares y bordes romos, con aumento de tamaño relativo del lóbulo caudado. Bazo aumentado de tamaño, mide 14,5 cm. Desarrollo de circulación colateral espleno-portal. Calcificaciones en el lumen vesicular.

IMPRESIÓN:
Hallazgos compatibles con proceso inflamatorio-infeccioso pulmonar multifocal. Pequeñas adenopatías mediastínicas. Signos de daño hepático crónico asociado hipertensión portal. Colelitiasis.